Informe de TC de tórax
Antecedentes clínicos: Linfoma en estudio.
Hallazgos: Tráquea y bronquios permeables. Pequeños tapones mucosos bronquiales y bronquiolares bilaterales de predominio en ambos lóbulos inferiores. Nódulo de 4 mm periférico en lóbulo superior izquierdo (imagen 92). Atelectasia subsegmentaria lingular. No se identifican áreas de condensación. No se observa derrame pleural. Corazón levemente aumentado de tamaño a expensas de cavidades izquierdas, con diámetro ventricular de 52 mm y área auricular de aproximadamente 25 cm². Aorta de calibre normal, con placas de ateroma mixtas en las paredes. Ateromatosis en origen de tronco vasculares supraaórticos no obstructiva. Origen de arteria vertebral izquierda desde el cayado aórtico. Arteria pulmonar de calibre normal, que mide 26 mm. Múltiples calcificaciones en arterias coronarias. No se identifican adenopatías en mediastino. Glándula tiroides con pequeños nódulos no mayores de 3 mm bilaterales. Fractura impactada de cabeza y cuello humeral derecho ya conocido. Derrame articular glenohumeral ipsilateral. Secuelas de fracturas antiguas consolidadas en arcos anteriores costales bilaterales.
Impresión: Signos inflamatorios de la vía aérea. Leve cardiomegalia a expensas de cavidades izquierdas. Fractura impactada reciente en húmero proximal derecho. Ateromatosis aortocoronaria y de tronco vasculares supraaórticos.